DESCRIPCIÓN DE HALLAZGOS: Tráquea y bronquios fuentes permeables, con algunas imágenes de secreciones en su lumen. Extenso enfisema paraseptal y centrolobulillar bilateral, mayor en los lóbulos superiores. Nódulo pulmonar derecho, con broncograma aéreo, de bordes espiculados, ubicada en el segmento posterior del lóbulo superior derecho, que mide aproximadamente 29 x 23 mm. Nódulo sólido en el segmento ápico posterior del lóbulo superior izquierdo de 10 mm. Masa hiliar derecha de aproximadamente 44 x 40 mm., con áreas hipodensas, que compromete las ramas arteriales e invade el bronquio para el lóbulo medio. No se observa focos de condensación. No se observa derrame pleural. Grandes vasos mediastínicos de calibre conservado, con placas de ateroma mixtas parietales aórticas y en troncos supraaórticos. Corazón de tamaño normal. Calcificaciones en arterias coronarias y en plano valvular mitral. Linfonodos mediastínicos paratraqueales inferiores bilaterales, sub-aórticos e hiliares izquierdos de hasta 8 mm. Hernia diafragmática posterior derecha con contenido adiposo. Imágenes focales hipervasculares hepáticas, las de mayor tamaño en el lóbulo derecho comprometiendo un área de aproximadamente 8.3 cm. Algunos linfonodos axilares bilaterales menores de 10 mm. Fracturas costales de aspecto antiguo. Nódulo cutáneo derecho de 12 mm.
IMPRESIÓN DIAGNÓSTICA: Masa sólida central en el lóbulo medio de aspecto neoplásico. Nódulo pulmonar del lóbulo superior derecho espiculado, sospechoso también de una lesión neoplásica. Nódulo pulmonar izquierdo de naturaleza indeterminada. Extenso enfisema pulmonar. Linfonodos mediastínicos e hiliares bilaterales levemente aumentados de tamaño. Ateromatosis cálcica aórtica, de troncos supraaórticos y de arterias coronarias. Lesiones focales hepáticas que pueden corresponder a implantes secundarios.